Informe de TC de tórax

Descripción de hallazgos:
Árbol traqueo-bronquial principal permeable. Pulmones adecuadamente insuflados, sin imágenes de condensación. Atelectasias subsegmentarias basales izquierdas. Superficies pleurales y pericardio sin alteraciones. Corazón de tamaño normal. Grandes vasos mediastínicos de trayecto y calibre normales. Ateromatosis aórtica y de arterias coronarias. No se observan linfonodos mediastínicos aumentados de tamaño. Pequeña hernia diafragmática posterior derecha, con contenido graso. Deformidad del séptimo arco costal posterior derecho que puede ser secuelar. Esqueleto torácico sin lesiones traumáticas ni infiltrativas evidentes.

Impresión:
Ateromatosis aórtica y de arterias coronarias.